TC DE TÓRAX
DESCRIPCIÓN DE HALLAZGOS: Arbol traqueobronquial principal permeable. Material hipodenso compatible con secreciones ocupando parcialmente el lumen de la tráquea cérvico-torácica. Derrame pleural derecho moderado, con elementos hiperdensos adosados a las hojas pleurales compatibles con material de pleurodesis, el derrame remanente se distribuye en torno al lóbulo inferior y en el plano cisural mayor, determinando atelectasia lobar inferior. Mínimo derrame pleural izquierdo, elevación del hemidiafragma izquierdo que determina atelectasia del lóbulo inferior izquierdo. Nódulo pulmonar de 12 mm en la periferia del lóbulo superior derecho, el cual no ha variado al comparar con estudio disponible del año 2009. Ambos campos pulmonares presentan engrosamiento de septos interlobulillares más evidentes en lóbulos inferiores compatible con edema pulmonar. No observo condensación parenquimatosa ni lesiones cavitadas. No observo adenopatías mediastínicas. Aorta y arteria pulmonar mantienen calibre normal. Corazón de tamaño normal. Calcificaciones de arterias coronarias. No observo alteraciones pericárdicas. Sonda enteral por esófago torácico con extremo distal dirigido al abdomen. Abundante enfisema de partes blandas de la pared torácica y el cuello, sin demostrarse filtración de vía aérea. Vía venosa central subclavia izquierda con extremo distal en vena cava superior.
IMPRESIÓN DIAGNÓSTICA: Atelectasia de ambos lóbulos inferiores. Derrame pleural derecho de moderada cuantía, con componente intracisural. Nódulo pulmonar de lóbulo superior derecho, estable desde el año 2009. Ateromatosis coronaria.